TOMOGRAFÍA COMPUTADA DE TÓRAX
DESCRIPCIÓN DE HALLAZGOS: Artefacto de movimiento respiratorio. Tráquea y bronquios principales permeables. No se observa focos de consolidación. Banda atelectasica del segmento lateral del lóbulo medio. No se observa neumotórax ni derrame pleural. Grandes vasos mediastínicos de calibre normal. Como variante anatómica, la arteria carótida común izquierda se origina del tronco arterial braquio cefálico. Múltiples placas de ateroma calcificadas en aorta, tronco supraaórticos y arterias coronarias. No se identifica linfonodos mediastínicos aumentados de tamaño.
IMPRESIÓN: Ateromatosis cálcica de aorta, tronco supraaórticos y arterias coronarias. Resto del examen sin hallazgos de significado patológico específico.